Tomografía computada de tórax
Hallazgos: Tubo endotraqueal a 30 mm de la carina. Árbol traqueo-bronquial principal permeable. Pulmones maracadamente hipoinsuflados. Condensación-atelectásica subtotal de ambos lóbulos inferiores, de mayor tamaño que en estudio previo. Focos de relleno alveolar en los segmentos apicoposterior del LSI y lateral del LM. Leve derrame pleural bilateal, no presente en estudio previo. Corazón y grandes vasos, sin cambios. Pericardio sin alteraciones. No se observan linfonodos mediastínicos aumentados de tamaño. Catéter yugular y subclavio izquierdos con extremos distales en VCS. Sonda enteral con extremo distal en cavidad gástrica. Resto sin cambios significativos.